TC de tórax
Descripción de hallazgos: Vía aérea principal permeable. Banda atelectásica cicatricial en el segmento anterior del lóbulo superior derecho. No se observa focos de condensación. Focos de vidrio esmerilado periféricos en los segmentos superiores de los lóbulos inferiores, discretamente mayor a izquierda, estaban presentes en examen previo. Densidades centrolobulillares pequeñas en vidrio esmerilado periféricas en los lóbulos superiores. Pequeño nódulo poligonal subpleural en el lóbulo superior izquierdo, compatible con linfonodo intrapulmonar. No se observa nódulos pulmonares de carácter sospechoso ni derrame pleural. Grandes vasos mediastínicos de calibre normal. Placas de ateroma parietales calcificadas y no calcificadas aórticas y en el origen de la arteria subclavia izquierda. Corazón de tamaño normal, no se observa derrame pericárdico. Calcificaciones en arterias coronarias. No se observaron adenopatías según criterio de tamaño. Pequeña hernia hiatal por deslizamiento. Sin lesiones óseas de carácter agresivo.
Impresión diagnóstica: Ateromatosis aortocoronaria. Signos de bronquiolitis respiratoria y vidrio esmerilado en lóbulos inferiores, sin variaciones, posiblemente en relación con hábito tabáquico. Hernia hiatal.